Informe de TC de tórax
Hallazgos: Árbol tráqueo-bronquial principal permeable. Pulmones sin imágenes de condensación ni nódulos sospechosos. Pequeño quiste subpleural de 12 mm. Grandes vasos mediastínicos de trayecto y calibre normal. No se observa derrame pleural. No se observa linfonodos mediastínicos aumentados de tamaño. Corazón de tamaño normal. Nódulos tiroideo izquierdo de 2.8 cm. Quistes renales derechos.
Impresión: Examen sin hallazgos sugerentes de diseminación secundaria en el tórax. Nódulo tiroideo izquierdo.